TOMOGRAFÍA COMPUTADA DE TÓRAX
HALLAZGOS: Vía aérea principal permeable. Pulmones poco insuflados. No identifico focos de condensación. Opacidades lineales y en banda de aspecto atelectásico en lóbulo superior derecho y atelectasias pasivas en ambos lóbulos inferiores. No se identifican nódulos sospechosos. Derrame del pleural leve bilateral. Corazon de tamaño normal, sin derrame pericárdico. Grandes vasos mediastínicos de trayecto y calibre normal. Ateromatosis calcificada aorto-coronaria. calcificaciones parietales. Pequeño nódulo tiroideo derecho de 3 mm. Todo No se identifican adenopatías mediastínicas. Hernia hiatal por deslizamiento. Imagen quística ovalada en mediastino posterior adyacente a la pared anterior-izquierda del esófago torácico distal que mide 57 por 41 mm en sus ejes transversos. Fractura costal antigua del 10º arco costal posterior derecho. Erosión con bordes escleróticos del tercio proximal de la clavícula derecha. No identifico lesiones óseas de aspecto agresivo en esqueleto torácico.
IMPRESIÓN: Derrame pleural bilateral leve. Imagen quística del mediastino posterior que podría corresponder a herniación asociada a ascititis ascendida a tórax, y menos probablemente a quiste de duplicación entérico. Hernia hiatal. Fractura antigua del 10° arco costal posterior derecho.